Informe de TC de tórax

Hallazgos:
Tráquea y bronquios principales permeables. Engrosamiento concéntrico de bronquios segmentarios inferiores, inespecífico. Pulmones adecuadamente insuflados, no se observa condensaciones ni nódulos sospechosos. Linfonodos mediastínicos menores de 10 mm. Superficies pleurales conservadas, sin derrame. Corazón de tamaño normal. No se identifica derrame pericárdico. Aorta torácica presenta múltiples placas hipodensas en el cayado y aorta descendente. Placa ateromatosa cálcica del cayado aórtico. Nódulo tiroideo izquierdo de 18 mm. Esqueleto torácico sin lesiones infiltrativas. Espondilosis multisegmentaria dorsal.

Impresión:
Ateromatosis difusa de la aorta intratorácica. Nódulo tiroideo izquierdo, que se sugiere estudiar dirigidamente.